Descripción de hallazgos:
Árbol tráqueo bronquial principal permeable. Derrame pleural bilateral, con algunos signos de tabicación, de menor cuantía que en examen previo. Se asocian a fenómenos de atelectasia pasiva en los lóbulos inferiores, de menor tamaño que en examen previo. Disminución de tamaño de los focos de atenuación en vidrio esmerilado en los lóbulos superiores. Corazón de tamaño normal. Calcificaciones en válvulas mitral y aórtica. Grandes vasos mediastínicos de calibre y trayecto normales. Calcificaciones parietales en aorta y tronco supra aórtico. Numerosas masas y nodulos paravertebrales bilaterales, sin cambios. Persisten sin cambios, linfonodos cervicales y mediastínicos aumentados de tamaño. No identifico lesiones óseas destructivas. Fracturas costales bilaterales antiguas.

Impresión:
Derrame pleural bilateral, de menor cuantía que en examen previo. Opacidades en vidrio esmerilado bilaterales, de menor cuantía con respecto al estudio previo. Masas paravertebrales, adenopatías mediastínicas y cervicales, sin cambios.